HALLAZGOS: Vía aérea principal permeable. No se observa imágenes de condensación. Persiste pequeño nódulo de 3 mm en el segmento anterior del lóbulo superior derecho, sin variaciones. No se observa derrame pleural. Aorta torácica y tronco de la arteria pulmonar de calibre normal. Corazón de tamaño normal. Linfonodos mediastínicos de tamaño normal. Pequeña hernia hiatal por deslizamiento. Reservorio de quimioterapia en pared torácica anterior izquierda con catéter con extremo en vena cava superior. Disminución de calibre de la vena braquiocefálica izquierda en relación al trayecto de dicho catéter.
IMPRESIÓN DIAGNÓSTICA: Pequeño nódulo pulmonar derecho estable en tamaño. Signos de trombosis venosa crónica de vena braquiocefálica izquierda.